TC de tórax
Hallazgos: Examen técnicamente adecuado, con buena opacificación de la arteria pulmonar y sus ramas. No se observan defectos de llene en el árbol arterial pulmonar compatibles con trombos. Tronco de la arteria pulmonar de 29 mm de diámetro. Cámaras cardiacas de tamaño aumentado, con relación VD/VI < 1, impresiona cardiomegalia a expensas de cámaras izquierdas en este estudio no gatillado. Grandes vasos mediastínicos tortuosos, con placas calcificadas parietales en arco aórtico y aorta descendente. No se observan linfonodos mediastínicos aumentados de tamaño. Superficies pleurales y pericardio sin alteraciones. Árbol traqueo-bronquial principal permeable. Pulmones hipoinsuflados, con extenso vidrio esmerilado, probablemente secundario a hipoventilación, con disminución de volumen de ambos lóbulo inferiores. Leve enfisema paraseptal bilateral. No se observan imágenes de condensación ni nódulos mayores a 3mm. Importante hipercifosis de la columna dorsal. Esqueleto torácico sin lesiones traumáticas ni infiltrativas evidentes.
Impresión diagnóstica: Examen sin evidencias de tromboembolismo pulmonar. Leve enfisema parasepatal bilateral. Ateromatosis aórtica.